Tomografía computada de tórax

Hallazgos:
Árbol traqueo-bronquial principal permeable. Estabilidad de los nódulos sólidos en el segmento anterior de lóbulo superior derecho y língula, miden 3 y 5 mm respectivamente (imagen 94 y 157). No han aparecido nuevos nódulos. Quiste en el segmento basal posterior izquierdo, sin cambios. Superficies pleurales y pericardio sin alteraciones. Corazón de tamaño normal. Grandes vasos mediastínicos de trayecto y calibre normales. Leve ateromatosis aórtica. No se observa linfonodos mediastínicos aumentados de tamaño. Esqueleto torácico sin lesiones traumáticas ni infiltrativas evidentes. Gran hernia hiatal paraesofágica con ascenso del fondo y parte del cuerpo gástrico.

Impresión diagnóstica:
Nódulos pulmonares sin cambios. Hernia hiatal. Resto del estudio sin cambios significativos.